Tomografía computada de tórax
Descripción de hallazgos: Árbol traqueo-bronquial principal permeable. Trazas de enfisema. No se observa imágenes de condensación ni nódulos sospechosos. No se identifica derrame pleural ni pericárdico. Corazón de tamaño normal. Grandes vasos mediastínicos de trayecto y de calibre normales. No se observan linfonodos mediastínicos aumentado de tamaño. Esqueleto torácico sin lesiones traumáticas ni infiltrativas Aumento de tamaño difuso de la tiroides. Pequeña hernia hiatal por deslizamiento.
Impresión: Examen sin evidencia diseminación torácica. Bocio difuso.